TC de tórax
Descripción de hallazgos: Árbol traqueobronquial principal permeable. Alteración difusa del parénquima pulmonar caracterizado por: engrosamiento intralobulillar irregular, asociado a distorsión de la arquitectura pulmonar, escasas áreas de panalización. Dichas alteraciones se distribuyen en ambos campos con compromiso predominante periférico y basal. Pericardio sin alteraciones. No se observan linfonodos mediastínicos aumentados de tamaño. Corazón de tamaño normal. Grandes vasos mediastínicos de trayecto y calibre normales. Calcificaciones en válvula aortica y placas calcificadas en arco aórtico y vasos supra-aórticos, Cambios degenerativos en columna vertebral dorsolumbar, con fractura por aplastamiento de la 7ª vertebra dorsal.
Impresión: Enfermedad pulmonar intersticial fibrosante consistente con UIP Calcificaciones de la valvula aórtica. Ateromatosis aortica Aplastamiento de la 7ª vertebra dorsal